TOMOGRAFÍA COMPUTADA DE TÓRAX
DESCRIPCIÓN DE HALLAZGOS: Árbol traqueo-bronquial principal permeable. Discreto engrosamiento difuso de las paredes bronquiales. Pulmones adecuadamente insuflados, sin imágenes de condensación ni nódulos sospechosos. Discreto vidrio esmerilado en segmentos basales laterales de los lóbulos inferiores, inespecífico. Superficies pleurales y pericardio sin alteraciones. Corazón de tamaño normal. Grandes vasos mediastínicos de trayecto y calibre normales. No se observa linfonodos mediastínicos aumentados de tamaño. Esqueleto torácico sin lesiones. Hernia hiatal por deslizamiento.
IMPRESIÓN: Pequeña hernia hiatal.